Tomografía computada de tórax
Antecedentes clínicos: Sarcoma de Ewing el año 2014. Recidiva intercostal derecha. Quimioterapia. Se compara con tomografía de octubre de 2018.
Descripción de hallazgos: Tráquea y bronquios permeables. No se observan focos de condensación. Persiste una opacidad nodular alargada apical derecha inespecífico, de 10 mm que estaba presente en el estudio previo (imagen 66) pero no en el examen del año 2014. Se ha resuelto una opacidad en vidrio esmerilado periférico en el lóbulo superior derecho. Nódulo de 3 mm en el lóbulo superior izquierdo, sin cambios desde el año 2014. No se observa derrame pleural. Corazón y grandes vasos sin cambios. No se observan adenopatías hiliares o mediastínicas. Linfonodos cervicales inferiores y axilares normales. La lesión de pared torácica derecha ha disminuido significativamente de tamaño normal, medía 30 mm y mide 18 mm en este control. No han aparecido otras lesiones. Estructura ósea sin imágenes destructivas o infiltrativas.
Impresión: Nódulo de pared torácica derecha de menor tamaño que en estudio anterior. Opacidad nodular apical derecha sin cambios significativos.